Informe de TC de tórax

Descripción de hallazgos:
Tubo traqueal bien posicionado. Tráquea y bronquios principales permeables. Consolidación del lóbulo inferior derecho, de leve menor densidad. Se ha agregado consolidación parcial del lóbulo inferior izquierdo, y opacidades peribronquiales en el lóbulo superior derecho. Condensación parcial periférica que en la región anterior del lóbulo superior izquierdo. Enfisema leve, bullas subpleurales la de mayor tamaño en vértice derecho. Derrame pleural bilateral de escasa cuantía. Esófago torácico moderadamente dilatado, con contenido alimentario. Corazón y vasos mediastínicos de calibre y trayecto normal, adenopatías paratraqueales y subcarinales. Reservorio en pared torácica superior derecha con extremo de catéter en vena cava superior. Edema generalizado. Vías venosas por yugular izquierda con extremo en tronco venoso y vena cava superior.

Impresión:
Compatible con neumonía multifocal, el foco de lóbulo inferior derecho ha disminuido levemente de densidad , han aparecido focos nuevos en lóbulo inferior izquierdo, y en lóbulo superior izquierdo. Leve derrame pleural bilateral. Adenopatías mediastínicas posiblemente reactivas. Extenso edema generalizado.